Tomografía computada de tórax
Descripción de hallazgos: Árbol tráqueo-bronquial principal permeable. No se observa imágenes de condensación. Bandas parenquimatosas densas en el pulmón derecho, secundarias a cambios post quirúrgicos conocidos, sin variaciones. Nódulo sólido en el segmento basal posterior del lóbulo inferior derecho, adyacente al plano de sutura, ha aumentado significativamente de tamaño, actualmente mide 22 mm (Imagen 180), y en estudio previo medía 11 mm. No se evidencia cavitación actual. Nódulo sólido en el segmento ápico posterior del lóbulo superior izquierdo de 2 mm (Imagen 141), sin cambios significativos. No se identifican nuevos nódulos. Superficies pleurales y pericardio sin alteraciones. Corazón de tamaño normal. Grandes vasos mediastínicos de trayecto y calibre normales. No se identifica linfonodos mediastínicos aumentados de tamaño. Fractura antigua del VII arco costal posterior derecho. No se identifican otras lesiones óseas traumáticas ni infiltrativas. Reservorio de quimioterapia en región pectoral derecha, con catéter con extremo distal en vena cava superior.
Impresión: Aumento de tamaño de implante pulmonar basal derecho respecto a estudio previo. Resto del estudio sin cambios.